HALLAZGOS: Árbol tráqueo-bronquial principal permeable. Aorta de trayecto y calibre normal. Tronco de la arteria pulmonar de calibre aumentado, mide 32 mm a nivel de la bifurcación. Leve derrame pleural a derecha con condensación atelectásica de segmentos adyacentes. Moderado derrame pleural izquierdo con condensación atelectásica de segmentos adyacentes. Condensación del segmento lingular inferior. Engrosamiento liso de septos interlobulillares hacia lóbulos superiores. No se observa linfonodos mediastínicos aumentados de tamaño. Corazón de tamaño normal. Cateter venoso yugular derecho con extremo distal en vena cava superior. Sonda naso enteral avanzada hasta el abdomen.
IMPRESIÓN: Condensación del segmento lingular inferior. Derrame pleural bilateral, leve a derecha y moderado a izquierda, con atelectasia pasiva de segmentos adyacentes. Tronco de la arteria pulmonar de calibre aumentado lo que puede estar en el contexto de hipertensión pulmonar. Signos de edema pulmonar intersticial.